Tomografía computada de tórax

Hallazgos:
Árbol traqueo-bronquial principal permeable. Pulmones levemente hipoinsuflados, sin imágenes de condensación ni nódulos. No se observan focos de condensación o nódulos sospechosos. Pequeño foco de vidrio esmerilado en el lóbulo inferior izquierdo inespecífico. Superficies pleurales y pericardio sin alteraciones. Grandes vasos mediastínicos de trayecto y calibre normales. Aterosclerosis aórtica. Corazón de tamaño normal. No se observan linfonodos mediastínicos aumentados de tamaño. Esqueleto torácico sin lesiones traumáticas ni infiltrativas evidentes. Espondilosis dorsal baja con grandes puentes óseos.

Impresión:
Examen sin hallazgos sugerentes de diseminación en el tórax. Aterosclerosis aórtica.